Informe de TC de tórax

Descripción de hallazgos:
Arbol tráqueo bronquial principal permeable. Se presencia de algunas bronquiectasias cilíndricas a nivel de los segmentos basales de ambos lóbulos inferiores, asociado a aumento de grosor de las paredes bronquiales, impactación mucosa de bronquios subsegmentarios, “arbol en brote” por compromiso de via aérea periférica y pequeñas bandas atelectásicas subsegmentarias bibasales y a nivel de la língula. Leve enfisema centro acinar bilateral. Grandes vasos mediastinos de trayecto y calibre normal. Ateromatosis cálcica de la aorta y de ambas arterias coronarias. Corazón de tamaño normal. Superficies pleurales y pericardio sin alteraciones. Linfonodos mediastínicos de tamaño normal. En el lóbulo hepático izquierdo se observa pequeño quiste simple de 12 mm y en el riñón derecho se observa parcialmente imagen focal calcirficada de 14 mm.

Impresión:
Enfermedad de la vía aérea, caracterizada por bronquiectasis cilíndricas basales bilaterales , probablemente infectadas a izquierda. Quiste simple hepático. Nódulo calcificado renal derecho, que se sugiere estudiar dirigidamente con tomografía computada.